TOMOGRAFÍA COMPUTADA DE TÓRAX
HALLAZGOS: Árbol traqueo-bronquial principal permeable. Atelectasias bibasales subsegmentarias. Focos de condensación atelectásicos bibasales. Opacidades en árbol en brote en el lóbulo medio e inferior derecho. Opacidad mal delimitada en vidrio esmerilado en el lóbulo superior derecho. Derrame pleural bilateral, leve a izquierda y laminar a derecha, sin realce de las hojas pleurales. Pericardio sin alteraciones. Corazón de tamaño normal. Grandes vasos mediastínicos de trayecto y calibre normales. No se observan linfonodos mediastínicos mayores de 10 mm de diámetro menor. Esqueleto torácico sin lesiones traumáticas ni infiltrativas evidentes. Reservorio de quimioterapia a derecha, con extremo distal de su catéter en aurícula derecha. Vía venosa subclavia izquierda con extremo distal en vena cava superior. Sonda enteral avanzada hacia el abdomen. Se aprecia material de contraste en el interior del lumen esofágico, sin demostrar evidencia de filtración de este, así como tampoco colecciones periesofágicas.
IMPRESIÓN DIAGNÓSTICA: Focos de condensación bibasales, focos en vidrio esmerilado del lóbulo superior y de bronquiolitis en base derecha, de aspecto inflamatorio-infeccioso. Derrame pleural bilateral, leve a izquierda y laminar a derecha.